TC DE TÓRAX

HALLAZGOS:
El sistema arterial sistémico muestra el tronco arterial braquiocefálico derecho y sus ramas, la arteria carótida común izquierda y la arteria subclavia izquierda de calibre y trayecto conservado, permeables. La arteria carótida común izquierda nace del tronco braquiocefálico, como variante constitucional. Aorta torácica de calibre y trayecto normal. La circulación pulmonar arterial y venosa de configuración normal. No se observan defectos de llene en el árbol arterial pulmonar compatibles con trombos. Tronco de la arteria pulmonar de 25 mm de diámetro. El sistema venoso extratorácico muestra severa disminución de calibre de la confluencia yugulosubclavia derecha, con extensión al tercio proximal de la vena subclavia y yugular, y algunas calcificaciones parietales, compatible con trombosis crónica. Catéter venoso central yugular izquierdo, con extremo distal en aurícula derecha. En el trayecto del catéter no se observa contraste en la periferia en la yugular y el tronco braquiocefálico, lo que sugiere una trombosis crónica a este nivel. La vena subclavia izquierda se observa permeable. Colaterales venosas en pared torácica y el mediastino. Venas cava superior e inferior permeables y de calibre normal, sin trombos. Sistema ácigos sin alteraciones. No se observa dilataciones aneurismáticas, flaps de disección ni signos de sangrado activo. No se observa adenopatías mediastínicas ni hiliares. Superficies pleurales y pericardio sin alteraciones. Árbol traqueo-bronquial principal permeable. Pulmones de volumen adecuado, sin imágenes de condensación ni nódulos sospechosos. Esqueleto torácico sin lesiones traumáticas ni infiltrativas evidentes. Nódulo tiroideo izquierdo de 11 mm. Quiste renal derecho de 6 mm, y otra imagen quística de 18 mm, parcialmente visualizada, adyacente al riñón derecho.

IMPRESIÓN:
Compatible con trombosis crónica de la confluencia yugulo-subclavia a derecha, y de trayecto del catéter central en la vena yugular y tronco braquiocefálico izquierdo. Nódulo tiroideo izquierdo. Puede caracterizarse mejor con ultrasonido. Quiste renal derecho e imagen quística adyacente al mismo riñón.